TOMOGRAFÍA COMPUTADA DE TÓRAX
HALLAZGOS: Árbol tráqueo-bronquial principal permeable. Grandes vasos mediastínicos de trayecto y calibre normal. Calcificaciones parietales en arco aórtico y aorta descendente. Gruesas calcificaciones en la válvula aórtica. Pulmones en espiración, Aumento de la densidad en vidrio esmerilado de ambos pulmones, posiblemente por la hipoinsuflación. Aumento de grosor de septos interlobulillares y del intersticio axial peribroncovascular. Derrame pleural de escasa cuantía derecho. Pequeño derrame intracisural izquierdo. Atelectasias subsegmentarias pasivas en relación a derrame pleural. No se observa linfonodos mediastínicos aumentados de tamaño. Corazón de tamaño aumentado.. Calcificaciones en arterias coronarias Osteofitos anteriores en vértebras dorsales.
IMPRESIÓN: Signos de edema pulmonar cardiogénico. Ateromatosis calcica aortica y coronaria Calcificaciones valvulares aorticas.